INFORME DE TC DE TÓRAX

HALLAZGOS:
Vía aérea principal permeable. Persiste derrame pleural bilateral leve. Han aumentado levemente las atelectasias basales bilaterales. Han aparecido focos de vidrio esmerilado en el segmento superior del lóbulo inferior derecho y, en menor medida, en el segmento posterior del lóbulo superior derecho. No se observa nódulos. Grandes vasos mediastínicos de calibre normal. Corazón de adenomas. No se observa derrame pericárdico. Enfisema de partes blandas en el hemitórax izquierdo en relación a trayecto de catéter de derivación. No se observa lesiones óseas destructivas. Neumoperitoneo.

IMPRESIÓN:
Leve derrame pleural bilateral. Aparición de focos de vidrio esmerilado en el pulmón derecho, que pueden ser de origen inflamatorio. Leve aumento de las atelectasias bibasales.